TC de tórax
Hallazgos: Cambios post quirúrgicos en el mediastino anterior. No se observa masa residual ni signos de recidiva local. Algunos ganglios paratraqueales altos de tamaño en límites normales. La aorta y la arteria pulmonar son de calibre normal. Corazón de tamaño conservado. No hay derrame pleural ni derrame pericárdico. Las imágenes del abdomen superior no muestran hallazgos significativos que consignar. Tráquea y vía aérea central de calibre normal, pulmones bien insuflados, sin nódulos ni masas. Atelectasia plana en la língula.
Impresión: Sin evidencias de recidiva.